Descripción de hallazgos:
Examen limitado por artefacto de movimiento respiratorio. En tráquea se observa focalmente escaso contenido líquido con burbujas de gas. Pulmones poco insuflados. En ambos lóbulos inferiores, se observan algunas imágenes en vidrio esmerilado, a derecha asociado a varios focos de relleno alveolar confluentes en el segmento superior. Quiste de contenido aéreo en el segmento superior del lóbulo inferior derecho. No se observan nódulos mayores a 6 mm. Bronquio segmentario superior derecho presenta pequeñas imágenes compatibles con contenido. No se observa derrame pleural ni pericárdico. Corazón de tamaño normal. Grandes vasos mediastínicos de trayecto y calibre normales. No se observan linfonodos mediastínicos aumentados de tamaño. Esqueleto torácico con cambios degenerativos.

Impresión:
Hallazgos sugerentes de neumonía aspirativa. Quiste aéreo derecho.